INFORME DE TC DE TÓRAX
HALLAZGOS: Árbol tráqueo-bronquial principal permeable. No se identifica imágenes de condensación. Persiste opacidad nodular irregular peribronquiolar periférica de 7 mm, en segmento apical del lóbulo superior derecho (imagen 51), sin cambios. Pequeños nódulos sólidos y subsólidos de 5 mm en segmento superior del lóbulo inferior izquierdo (imagen 135), de 6 mm en la língula (imagen 156) y en el segmento anterior del lóbulo superior derecho de 2 mm (imagen 95), estables. No se observa nuevos nódulos. Quiste pulmonar de 13 mm basal derecho, inespecífico. Bandas parenquimatosas de aspecto a secuelar post actínico en el pulmón derecho. Superficie pleural sin alteraciones. Corazón de tamaño normal. No se identifica derrame pericárdico. Grandes vasos mediastínicos de calibre y trayecto conservado. Placas de ateroma calcificadas aórticas. No se observa adenopatías mediastínicas ni axilares. Signos de mastectomía parcial derecha. Esqueleto torácico sin evidencia de lesión infiltrativa ni traumática.
IMPRESIÓN DIAGNÓSTICA: Opacidad nodular focal del lóbulo superior derecho, sin cambios significativos. Pequeños nódulos pulmonares bilaterales estables. Ateromatosis aórtica.